Tomografía computada de tórax
Descripción de hallazgos: Válvula aórtica bicúspide de velos finos, no calcificados, sin cambios. Dilatación aneurismática fusiforme de la aorta torácica que inicia inmediatamente distal al anillo valvular, extendiéndose hasta el arco aórtico previo al origen del tronco braquiocefálico. Presenta un diámetro máximo de 50 mm a nivel de la aorta ascendente proximal. Hacia distal, la aorta retoma su calibre normal. En todo su trayecto la aorta exhibe su pared fina y regular. No se identifican otras dilataciones en el resto de la aorta torácica y porciones visibles de la aorta abdominal. Cambios por cirugía de reparación de coartación aórtica, caracterizados por irregularidad parietal y presencia de clips perivasculares sin cambios. Medidas de la aorta: Aorta torácica presenta los siguientes calibres: Segmento Medida (mm) Anillo valvular aórtico 23 x 20 Porción sinusal 34 x 31 Unión sino-tubular 35 x 33 Aorta ascendente proximal 50 x 47 Aorta ascendente distal 28 x 27 Arco aórtico transverso 20 x 20 Arco aórtico distal 17 x 17 Istmo 17 x 16 Aorta descendente 16 x 16 Aorta infradiafragmática 16 x 14 Aorta a la altura del tronco celíaco 15 x 15 Aorta a la altura de la arteria mesentérica superior 13 x 13 Aorta a la altura de las arterias renales 12 x 12 Tronco de la arteria pulmonar de 18 mm de diámetro. Corazón de tamaño normal. Linfonodos mediastínicos de tamaño normal. Clips quirúrgicos en mediastino medio y en superficie pleural izquierda. Sin derrame pleural. Pericardio sin alteraciones. Árbol traqueo-bronquial principal permeable. Pulmones sin imágenes de condensación, persiste el nódulo subsólido de 4 mm en lóbulo inferior izquierdo (imagen 145), sin cambios significativos de su en morfología y densidad. Esqueleto torácico sin lesiones relevantes. Cambios postquirúrgicos de cirugía bariátrica.
Impresión: Coartación aórtica reparada. Dilatación aneurismática de la aorta ascendente, sin cambios significativos y sin signos de complicación. Nódulo pulmonar izquierdo estable.